TC de tórax

Hallazgos:
Examen técnicamente adecuado, con buena opacificación de la arteria pulmonar y sus ramas. No se observan defectos de llene en el árbol arterial pulmonar compatibles con trombos. Tronco de la arteria pulmonar de calibre aumentado, mide 32 mm de diámetro. Cardiomegalia a expensas de cámaras izquierdas, con relación VD/VI < 1. Grandes vasos mediastínicos sin alteraciones. Aorta elongada. No se observan linfonodos mediastínicos aumentados de tamaño. Superficies pleurales y pericardio sin alteraciones. Árbol traqueo-bronquial principal permeable. Atelectasias subsegmentarias bibasales No se identifican condensaciones ni nódulos mayores de 4 mm. Hipercifosis. Cambios degenerativos de columna dorsal. No se observan lesiones traumáticas ni destructivas evidentes. Clip quirúrgico en mama izquierda.

Impresión diagnóstica:
Examen sin evidencias de tromboembolismo pulmonar. Cardiomegalia. Aumento del calibre del tronco de la arteria pulmonar